Informe de TC de tórax
Descripción de hallazgos: Tráquea y bronquios principales permeables. Estructuras vasculares mediastínicas de trayecto y calibre normales. Escasas placas calcificadas en las paredes aórticas. No se observa linfonodos mediastínicos aumentados de tamaño. Corazón de tamaño dentro de rangos normales. Pericardio fino. Marcada disminución de amplitud del disco T9-T10 con lesiones líticas en las plataformas vertebrales y aumento de las partes blandas adyacentes. Finas bandas atelectásicas en las bases pulmonares. Pequeño derrame pleural ocupando el seno costofrenico posterior derecho. Nodulos hipodensos hepaticos de apariencia quística.
Impresión: Sin hallazgos sugerentes de primario pulmonar. Imágenes sugerentes de espondilodiscitis T9-T10.